TC de tórax
Hallazgos: Vía aérea principal permeable. Discreta dilatación bronquial cilíndrica en los lóbulos inferiores. No se observa focos de condensación ni nódulos pulmonares de aspecto sospechoso. Nódulo de 2 mm en el segmento basal lateral del lóbulo inferior izquierdo (imagen 213) y en el segmento anterior del lóbulo superior izquierdo (97). Grandes vasos mediastínicos permeables y de calibre normal. Calcificaciones parietales en aorta descendente. No se observa derrame pleural ni nódulos pleurales. Corazón de tamaño normal, no se observa derrame pericárdico. Calcificaciones en arterias coronarias. Linfonodos mediastínicos normales. Pequeña hernia hiatal por deslizamiento. Engrosamiento parietal asimétrico sólido hipovascular del esófago en el tercio medio, de unos 9 cm de longitud en el eje craneocaudal, a la altura del bronquio fuente izquierdo ocupa aproximadamente un 80% de diámetro del lumen, se asocia a leve dilatación proximal. No hay impresiona infiltrar estructuras vecinas ni se observa cambios del tejido adiposo del mediastino. Calcificaciones mamarias derechas. Compromiso óseo mixto torácico, predominantemente en vértebras y arcos costales. Pequeños nódulos hipodensos tiroideos bilaterales.
Impresión: Engrosamiento parietal del esófago, que puede ser de origen neoplásico. Compromiso óseo mixto torácico, de aspecto secundario. Pequeños nódulos pulmonares izquierdos de naturaleza indeterminada. Ateromatosis aortocoronaria. Nódulos tiroideos.